TC de tórax
Antecedentes clínicos de Ca de colon en etapificación. Se dispone de tomografía computada previa del 20 de Noviembre del 2017 para comparar. Hallazgos. Tráquea y bronquios de calibre normal, permeables. Tenues opacidades en vidrio esmerilado en lóbulos superiores. Trazas de enfisema. No se han agregado lesiones nodulares pulmonares ni áreas de condensación. Persiste nódulo de 3 mm en lóbulo superior derecho (imagen 166) sin cambios. No se ha agregado derrame pleural. Corazón de tamaño normal. Arteria pulmonar de calibre conservado. Aorta de calibre en normal, con placas de ateroma parcialmente calcificadas en las paredes. Placas no calcificadas en origen del tronco vasculares supraaórticos, que no determinan estenosis significativa. No se identifican adenopatías mediastino. No se identifican lesiones óseas. Cambio degenerativos de la columna dorsal. Leve acuñamiento anterior del cuerpo vertebral de T11, determinado por fractura por insuficiencia.
Impresión: Control Ca de colon. Nódulo pulmonar en lóbulo superior derecho, estable. Signos de bronquiolitis respiratoria, asociado a mínimo enfisema.